Tomografía computada de tórax

Descripción de hallazgos:
Árbol traqueo-bronquial principal permeable. Pulmones sin imágenes de condensación ni nódulos sospechosos. Foco de enfisema en el segmento basal anteromedial del lóbulo inferior izquierdo. Superficies pleurales y pericardio sin alteraciones. Corazón de tamaño normal. Prótesis valvular aórtica. Calcificación del anillo mitral. Aorta ascendente mide 42 mm. Calcificaciones parietales de la aorta descendente. Menor calibre de las venas yugular interna y braquiocefálica izquierdas, con desarrollo de abundante circulación colateral venosa en el mediastino y en el hemitórax izquierdo. El resto de los grandes vasos mediastínicos de trayecto y calibre normales. No se observa linfonodos mediastínicos aumentados de tamaño. Cambios degenerativos en columna dorsal multisegmentarios. No se observa lesiones infiltrativas. Suturas metálicas esternales. Electrodos epicárdicos. Hernia diafragmática posterior izquierda con contenido adiposo, sin cambios. Signos de esofagectomía y ascenso gástrico, sin signos de colecciones, masas ni neumomediastino. Nódulo tiroideo derecho, heterogéneo, de 27 mm.

Impresión diagnóstica:
Examen sin evidencias de diseminación intratorácica. Leve dilatación de aorta ascendente, sin cambios significativos. Ateromatosis aórtica. Nódulo tiroideo derecho. Signos de trombosis venosa crónica yugular y braquiocefálica izquierdas.